Tomografía computada de tórax

Hallazgos:
Árbol traqueobronquial principal permeable. Nódulos (2) de 4 mm en lóbulo superior derecho (imagen 78) que en el estudio previo median menos de 2 mm. Nódulo cisural del campo pulmonar derecho de 3 mm que en estudio previo medía 1 mm (imagen 109). Varios nódulos de menos de 4 mm que no eran evidentes en estudio previo (ejemplo en imagen 153, 165, 168, 161). Nódulo del lóbulo medio de 4 mm (imagen 210) sin cambios. Corazón y vasos mediastínicos de calibre y trayecto normal. Moderada calcificación aórtica y coronaria. No observo derrame pleural ni pericárdico. No observo adenopatías mediastínicas. En la estructura ósea del tórax no observo lesiones destructivas.

Impresión:
Nódulos pulmonares, destacando algunos nuevos y otros que han aumentado tamaño. Ateromatosis aortocoronaria.